Tomografía computada de tórax
Hallazgos: Extenso derrame pericárdico con densidad de 12 UH, con espesor máximo de hasta 22 mm. Tenue realce pericardico lineal. No se demuestra colapso de cavidades derechas. Corazón aumentado de tamaño. Árbol tráqueo-bronquial principal permeable. Grandes vasos mediastínicos de trayecto y calibre normal. El tronco de la arteria pulmonar mide 25 mm. Calcificaciones de velos aorticos. Focos de condensación pulmonar bibasales, asociados a disminución de volumen de ambos lóbulos inferiores. Leve derrame pleural bilateral No se observa linfonodos mediastínicos aumentados de tamaño. En el hemiabdomen superior se identifica hepatomegalia.
Impresión: Signos de pericarditis, con derrame pericardico severo, sin evidencia de taponamiento a este método. Focos de condensacion-atelectasia bibasales. Esclerosis valvular aortica. Leve derrame pleural bilateral. Cardiomegalia. Hepatomegalia.